Tomografía computada de tórax
Descripción de hallazgos: Compromiso enfisematoso pulmonar bilateral avanzado, mayor en los lobulos superiores. Pequeño nódulo calcificado de aspecto residual en el lóbulo superior izquierdo. En el lóbulo superior derecho se observa una zona focal de atenuación en vidrio esmerilado y contorno irregular, de aproximadamente 1.5 cm de diámetro. El árbol traqueo bronquial principal se observa permeable. Las estructuras vasculares mediastínicas no presentan alteraciones, salvo algunas placas calcificadas en las paredes aórticas. El tronco de la arteria pulmonar se observa de calibre dentro de rangos normales. No se observa linfonodos mediastínicos aumentados de tamaño. Cámaras cardíacas de tamaño normal.
Impresión diagnóstica: Extenso enfisema pulmonar. Ateromatosis cálcica aórtica. Opacidad focal en vidrio esmerilado en el lóbulo superior derecho que se sugiere controlar por la posibilidad de que corresponda a lesión neoplásica.